Tomografía computada de tórax
Hallazgos: Examen técnicamente limitado por artefacto de movimiento respiratorio, que degrada la calidad del estudio. Aorta torácica permeable y de calibre conservado, sin imágenes parietales hiperdensas ni flap de disección. No se observa imágenes sugerentes de sangrado activo en el tórax. Orígenes de los troncos supraaórticos permeables. Tronco de la arteria pulmonar mide 25 mm, permeable. Cámaras cardiacas de tamaño conservado. Pericardio sin alteraciones. Calcificaciones en arterias coronarias. Catéter yugular derecho con su extremo vena braquiocefálica derecha. Catéter subclavio derecho con extremo distal en aurícula derecha. No se observa adenopatías mediastínicas. Tráquea y bronquios principales permeables, con secreciones en la tráquea. Severo derrame pleural derecho con densidad de agua, sin signos categóricos de loculación. Este derrame determina atelectasia de gran parte del lóbulo inferior derecho. Leve derrame pleural izquierdo con atelectasia subsegmentaria de los segmentos posteriores del lóbulo inferior izquierdo. Esqueleto torácico sin lesiones infiltrativas. Leve acuñamiento anterior del cuerpo vertebral D8. Sonda enteral avanzada a abdomen. Catéter de drenaje con extremo distal en el espacio pleural basal izquierdo. IMRESION RADIOLOGICA: Severo derrame pleural derecho y leve derrame pleural izquierdo. Ateromatosis coronaria.